TC de tórax
Descripción de hallazgos: Examen técnicamente adecuado, con buena opacificación de la arteria pulmonar y sus ramas. Se observan defectos de llene centrales asociados a dilatación arterial que comprometen todas las ramas segmentarias en forma bilateral, compatible con tromboembolismo pulmonar agudo. Tronco de la arteria pulmonar de 25 mm de diámetro. Cámaras cardiacas de tamaño conservado con relación VD/VI <1. Grandes vasos mediastínicos de calibre y trayecto normales. No se observan linfonodos mediastínicos aumentados de tamaño. Superficie pleural y pericardio sin alteraciones. Árbol traquebronquial principal permeable. No se observan focos de condensación ni nódulos pulmonares mayores de 3 mm sospechosos. Esqueleto torácico sin lesiones traumáticas ni infiltrativas evidentes. Nódulos suprarrenales bilaterales, el derecho de 15 mm con densidad de 2 UH y el izquierdo de 5 mm y -15 UH, compatibles con adenomas suprarrenales.
Impresión: Tromboembolismo pulmonar agudo multisegmentario bilateral sin signos de sobrecarga derecha. Nódulos suprarrenales bilaterales, compatibles con adenomas.